Hallazgos:
Derrame pleural moderado a derecha, con contenido de densidad líquida (12 UH). La superficie pleural no presenta engrosamientos o nódulos categóricos. Atelectasia parcial basal derecha. Árbol traqueo-bronquial principal permeable, presentando o de aspecto con un grado de los bronquios principales, bronco estenosis en el origen del lóbulo medio. Engrosamiento lineal fino de los septos interlobulillares, más evidente en el lóbulo superior derecho que pueden estar en contexto de aumento de presión hidroestática por reabsorción del derrame. El pulmón restante destaca la presencia de retículo de disposición subpleural, periférico, mayor en los lóbulos inferiores, sin presencia de panal, bronquiectasias por tracción ni áreas en vidrio esmerilado. No se demostró focos de condensación en este estudio. Nódulos sólidos bilaterales de hasta 6 mm de disposición aleatoria de hasta 6 mm ( imagen 81, 173, 191, 209). Mínimo enfisema pulmonar. Corazón de tamaño normal. Grandes vasos mediastínicos de trayecto y calibre normales. No se observan linfonodos mediastínicos aumentados de tamaño. Esqueleto torácico sin lesiones evidentes.

Impresión:
Derrame pleural derecho moderado que se sugiere estudiar dirigidamente. Hallazgos sugerentes de enfermedad intersticial fibrosante de limitada extensión y sin caracteres de especificidad, asociada a mínimo enfisema. Nódulos pulmonares de naturaleza indeterminada.